Descripción de hallazgos: Árbol traqueo-bronquial principal permeable. Opacidades con atenuación en vidrio esmerilado en el segmento posterior del lóbulo superior derecho y segmento basal posterior del lóbulo inferior derecho. En ambos ápices pulmonares, se identifican imágenes cistoídeas, la mayor de ellas a derecha, de 29 mm. Neumotórax leve derecho, que no determina desplazamiento de estructuras mediastínicas. Tubo de drenaje pleural derecho, con extremo distal apical ipsilateral. No se observa derrame pleural. Corazón de tamaño normal. Pericardio sin alteraciones. Grandes vasos mediastínicos de calibre y trayecto conservados. No se observa linfonodos mediastínicos aumentados de tamaño. Esqueleto torácico sin lesiones traumáticas ni infiltrativas evidentes. Mínimo enfisema de partes blandas de pared costal derecha en relación a sitio de ingreso de tubo pleural.
Impresión diagnóstica: Neumotórax derecho leve. Bulas biapicales.